INFORME DE TC DE TÓRAX

HALLAZGOS:
Árbol traqueo-bronquial principal permeable. Pequeños divertículos traqueales. Engrosamiento de las paredes bronquiales en los segmentos basales izquierdos, especialmente del segmento basal lateral. Impactación mucosa de ramas bronquiales de los segmentos basales lateral del LII y anterior del lóbulo superior izquierdo, asociado a micronódulos centrolobulillares que adoptan morfología de "árbol en brote". No se observa imágenes de condensación ni nódulos sospechosos. No se identifica derrame pleural ni pericárdico. Corazón de tamaño normal. Grandes vasos mediastínicos de trayecto y calibre normales. Leve ateromatosis aortica. No se observa linfonodos mediastínicos aumentados de tamaño. Esqueleto torácico sin lesiones traumáticas ni destructivas. Costilla cervical bilateral. Engrosamiento parietal concéntrico del fondo gástrico y unión gastroesofagica. Pequeña hernia diafragmática posterior izquierda con contenido adiposo.

IMPRESIÓN:
Signos de bronquiolitis infecciosa izquierda. Ateromatosis aórtica. Engrosamiento parietal del fondo gástrico y unión gastroesofagica, de aspecto neoplásico.